TC de tórax
Descripción de hallazgos: Línea venosa subclavia izquierda con extremo distal en vena cava superior. Árbol traqueo bronquial principal permeable. Grandes vasos mediastínicos de trayecto y calibre normal. Pulmones bien insuflados, sin sombras de condensación. Nódulo de 2 mm en segmento basal posterior de LII, sin variaciones Bandas atelectásicas en lóbulo superior e inferior izquierdo, y en lóbulo medio ya presentes en examen previo. No observo adenopatías mediastínicas. No se observa derrame pleural. Corazón de tamaño normal.
Impresión: Pequeño nódulo pulmonar de naturaleza indeterminada estable en tamaño.